Informe de TC de tórax

Hallazgos:
Vía aérea principal permeable. Leve ascenso de la cúpula frénica izquierda. Bandas atelectásicas bibasales. Condensación - atelectasia del segmento basal posterior del lóbulo inferior izquierdo, con discreta dilatación bronquiolar. Derrame pleural laminar bilateral. No se observa nódulos pulmonares. Grandes vasos mediastínicos de calibre normal, algunas calcificaciones parietales aórticas. Catéter yugular derecho con extremo distal en vena cava superior. Reservorio de quimioterapia subcutáneo torácico izquierdo con extremo distal de catéter en vena cava superior. No se observan lesiones óseas de carácter agresivo. Exostosis inferior en el tercio proximal de la clavícula izquierda. Glándula tiroides heterogénea y aumentada de tamaño. Corazón de tamaño normal, no se observa derrame pericárdico. Calcificaciones en arterias coronarias. No se observaron adenopatías. Hepatomegalia. Leve cantidad de líquido intraabdominal subfrénico izquierdo, cambios quirúrgicos de esplenectomía. Clips en la pared torácica en línea media.

Impresión diagnóstica:
Condensación - atelectasia basal izquierda y bandas atelectásicas bibasales, hallazgos no sugerentes de neumonía Covid 19. Ateromatosis aortocoronaria. Bocio.